Antecedentes clínicos: Obs neoplasia de colon.
Descripción de hallazgos: Tráquea y bronquios permeables. No se observan focos de condensación. Nódulo de 6 mm en el lóbulo inferior izquierdo (imagen 185), homogéneo y de contornos bien delimitados. Banda atelectásica subsegmentaria en el lóbulo inferior derecho y la língula. Placa pleural derecha extensa, de hasta 6 mm de grosor, parcialmente calcificada. No se observa derrame pleural. Aorta torácica y arteria pulmonar de calibre conservado. No se observan adenopatías hiliares. En el mediastino anterior se visualiza una imagen nodular alargada, adyacente a la pared de la aorta, de baja densidad y aspecto no agresivo que puede corresponder a un divertículo pericárdico. No se observan lesiones óseas destructivas o infiltrativas.
Impresión diagnóstica: Nódulo pulmonar izquierdo de naturaleza indeterminada.